Tomografía computada de tórax

Descripción de hallazgos:
Vía aérea central permeable. Moderado derrame pleural bilateral, de leve mayor cuantía a derecha, que determinan atelectasias pasivas del lóbulo inferior derecho y gran parte del lóbulo inferior izquierdo. En el restante parénquima evaluable no se observan focos de condensación ni nódulos sospechosos. Corazón de tamaño aumentado a expensas de ambas aurículas. Se observa un trombo intra cavitario en la aurícula derecha de 27 mm y otro de mayor tamaño en el aspecto posterior de la aurícula izquierda de 46 mm, ambos de distribución excéntrica. No se observa extensión a las venas pulmonares, vena cava ni ventrículos. Calcificaciones coronarias. Leve a moderado derrame pericárdico. Grandes vasos mediastínicos de trayecto calibre normales. Placas de ateroma en arco aórtico, aorta descendente y troncos supraaórticos. Catéter epicutáneo derecho con extremo distal en aurícula derecha. Marcapaso en el espesor del tejido celular subcutáneo de la región pectoral izquierda con extremo distal en VD. Pequeña adenopatía paratraqueal inferior derecha de 10 mm. No se observan adenopatías mediastínicas ni axilares. No se observa lesiones óseas destructivas.

Impresión:
Dilatación biauricular con trombos intracavitarios. Leve a moderado derrame pericárdico. Moderado derrame pleural bilateral, con atelectasias pasivas de ambos lóbulos inferiores. Ateromatosis aortocoronaria y de troncos supraaórticos.